Hallazgos:
Vía aérea principal permeable. Pulmones adecuadamente insuflados. Vidrio esmerilado de predominio periférico en todos los lóbulos pulmonares, algunas áreas con patrón en “empedrado” asociado a algunas bandas parenquimatosas en segmentos basales posteriores. No se identifica derrame pleural ni neumotórax. Corazón de tamaño normal, sin derrame pericárdico. Grandes vasos mediastínicos de trayecto y calibre normales. Sin adenopatías mediastínicas. Esqueleto torácico sin lesiones de aspecto agresivo.

Impresión:
Neumonía con patrón altamente sugerente de COVID-19.